Tomografía computada de tórax

Hallazgos:
Tráquea y bronquios fuentes permeables. Persiste condensación y atelectasia de parte del lóbulo superior y del segmento superior del lóbulo inferior a derecha, sin cambios significativos respecto de examen previo. Nódulo pulmonar sólido del lóbulo superior izquierdo, sin cambios significativos de tamaño, mide aproximadamente 26 mm. Enfisema centrolobulillar y paraseptal bilateral. No se observa derrame pleural ni neumotórax. Aorta permeable, con algunas placas de ateroma parietales. Persiste engrosamiento parietal concéntrico difuso y disminución de calibre de ambas arterias carótidas comunes, más acentuado a izquierda. Tronco de la arteria pulmonar de calibre normal. Corazón de tamaño conservado. Leve derrame pericárdico. Linfonodos mediastínicos de tamaño normal. Reservorio de quimioterapia en pared torácica anterior izquierda, con extremo distal del catéter en vena cava superior, asociado a defecto de llene en relación a la punta del catéter compatible con trombo. Disminución de calibre de la vena cava superior a nivel de su desembocadura en la aurícula derecha, permeable hacia distal. Esclerosis reactiva del aspecto medial de los arcos costales segundo al quinto a derecha en relación a la condensación del lóbulo superior.

Impresión:
Nódulo pulmonar sólido en el lóbulo superior izquierdo, estable en tamaño. Condensaciones y cambios atelectásicos pulmonares derechos, sin variaciones significativas. Enfisema pulmonar. Trombosis parcial de vena cava superior asociada a catéter. Engrosamiento parietal difuso de arterias carótidas comunes, mayor a izquierda, inespecífico.